Hallazgos: Se compara con TAC previo del 20.04.2009. Ha desaparecido el foco de aumento de densidad en el segmento basal, medial del lóbulo inferior izquierdo. El pequeño nódulo visible en el segmento basal medial del lóbulo inferior derecho ha disminuido de tamaño. Persisten las tenues densidades centrolobulillares en los lóbulos superiores y áreas de atenuación periférica en vidrio esmerilado en ambos pulmones, sin variaciones significativas. En el segmento basal, lateral del lóbulo inferior derecho se observa un pequeño nódulo periférico de 3 mm de diámetro, ya visible en controles previos y sin variaciones con respecto a este. Pequeño nódulo calcificado en el segmento apico posterior del l lóbulo superior izquierdo. El árbol tráqueo bronquial principal se observa permeable. Corazón de tamaño normal. No se observa derrame pleural.
Impresión: Las alteraciones descritas en parénquima pulmonar son compatibles con enfermedad pulmonar relacionada al tabaco.